Informe de TC de tórax

Hallazgos:
Árbol traqueo-bronquial principal permeable. Pulmones adecuadamente insuflados, sin imágenes de condensación ni nódulos. Superficies pleurales y pericardio sin alteraciones. No se observa neumotórax ni derrame pleural. Corazón de tamaño normal. Grandes vasos mediastínicos de trayecto y calibre normales. No se observan linfonodos mediastínicos aumentados de tamaño. Esqueleto torácico sin rasgos de fractura recientes. Se identifican cuerpos extraños (2) ovalados, con densidad metálica en el aspecto posterior del cuerpo de la escápula derecha, que determinan artefactos de endurecimiento de haz, que dificulta la evaluación de la cortical de la estructura ósea subyacente, en estas condiciones, sin signos de fractura evidentes. Enfisema de las partes blandas adyacentes. Cuerpo extraño (1) en el aspecto posterior de la escápula izquierda a la altura del tercer arco costal posterior izquierdo. Cuerpo extraño (1) en el tejido celular subcutáneo en el aspecto posterior en relación a C6 Cuerpos extraños (2) ubicados en el tejido celular subcutáneo y músculo dorsal ancho a la altura del séptimo arco costal posterior derecho. El resto los cuerpos extraños se caracterizaron en examen contemporáneo de abdomen..

Impresión diagnóstica:
Cuerpos extraños, con densidad metálica en los territorios descritos (4)